TC de tórax

Hallazgos:
Vía aérea principal permeable. Pequeñas bronquiectasias en el lóbulo inferior derecho, sin cambios. Las densidades nodulares centrolobulillares de los lóbulos superiores han disminuido significativamente, persistiendo algunas opacidades en vidrio esmerilado y leve engrosamiento septal. No se observa focos de condensación. Bandas atelectásicas en lóbulo superior derecho y lóbulos inferiores. Dos imágenes quísticas de hasta 6 mm en el lóbulo superior derecho. Banda parenquimatosa densa de aspecto residual en el lóbulo medio. No se observa derrame pleural ni nódulos pulmonares mayores de 3 mm. Tenues opacidades en vidrio esmerilado de distribución en parche en los lóbulos inferiores, inespecíficas. Persisten los linfonodos supraclaviculares, axilares y mediastínicos bilaterales e hiliares derechos aumentados de tamaño, sin variaciones. Corazón de tamaño normal. Grandes vasos mediastínicos de trayecto normal, con placas de ateroma mixtas parietales aórticas, una de ellas de superficie ulcerada, asociada a dilatación sacular en la pared lateral del arco, visible en examen previo. Pequeña hernia hiatal por deslizamiento.

Impresión:
Disminución de los signos de bronquiolitis infecciosa. Adenopatías supraclaviculares, axilares, mediastínicas e hiliares derechas sin cambios. Ateromatosis aórtica.